HALLAZGOS: Se identifica una gran masa pulmonar sólida con densidad de partes blandas en el lóbulo superior izquierdo, mide 7,4 x 6,9 x 6,1 cm en los diámetros transversal, anteroposterior y cefalocaudal respectivamente , de bordes parcialmente 10 definidos, contornos lobulados, de mayor compromiso en el segmento ápico-posterior y lingular, con pequeño foco de condensación, vidrio esmerilado adyacentes, y engrosamiento septal. La lesión realza en las fases contrastadas., compromete el mediastino rodeando parcialmente la arteria pulmonar izquierda a de su borde medial se ubica menos de 2 cm de la carina. Su estructura interna es algo heterogénea con áreas de menor densidad que puede corresponder a necrosis. Infiltra el bronquio superior izquierdo, parcialmente el bronquio segmentario lingular y la arteria segmentaria anterior de la arteria pulmonar. Se identifican múltiples nódulos pulmonares bilaterales, de distribución aleatoria, el mayor de ellos a derecha de 14 mm en el lóbulo inferior (imagen 200) y izquierda de 12 mm, también ubicada en el lóbulo inferior (imagen 228). Mínimo derrame pleural izquierdo. Corazón de tamaño normal. Leve derrame pericárdico. Aorta torácica y arteria pulmonar de calibre conservado. Adenopatías mediastínicas bilaterales, la mayor de ellas prevascular lateralizada izquierda de 22 mm en el eje menor. Lesión lítica, expansiva con compromiso de la cortical en la 6° costilla derecha, que compromete el aspecto lateral y anterior. No sobrepasa la cortical y presenta remodelado endostico. Puede corresponder a una displasia fibrosa. Pérdida de definición de la cortical del arco posterior de la tercera costilla derecha. Resto del esqueleto torácico sin lesiones destructivas
IMPRESIÓN: Masa pulmonar del LSI, con características de una lesión neoplásica, con invasión del tejido adiposo mediastínico en el lado izquierdo. Adenopatías mediastínicas bilaterales. Múltiples nódulos pulmonares bilaterales, compatibles con metástasis. Lesión lítica, expansiva de la 6° cositlla derecha que impresiona corresponder a una lesión benigna.